TC de tórax
Hallazgos: Arbol traqueo bronquial principal permeable. Enfermedad pulmonar intersticial con elementos de fibrosis, sin cambios al comparar con estudio anterior Enfisema y quistes pulmonares sin variaciones. Nódulo pulmonar de 6 mm en segmento apicoposterior izquierdo, sin cambios con respecto a examen previo. No se observa derrame pleural ni neumotórax. Aorta ascendente mide 26 mm. El tronco de la arteria pulmonar mide 25 mm. Placa de ateromas calcificadas aórticas. Linfonodos mediastinicos de tamaño normal. Corazón de tamaño normal. No se observa derrame pericárdico.
Impresión diagnóstica: Enfermedad pulmonar intersticial difusa de patrón inconsistente con UIP, sin cambios significativos con respecto a examen previo. Ateromatosis cálcica aórtica. Nódulo pulmonar izquierdo de naturaleza indeterminada.